Informe de TC de tórax

Descripción de hallazgos:
Arbol traqueo-broqueal permeable. Pulmones adecuadamente insuflados, sin imágenes de condensación ni nódulos sospechosos. Superficies pleurales y pericardio sin lesiones Corazón de tamaño normal. Grandes vasos mediastínicos de trayecto y calibre normales. No se observan linfonodos mediastínicos aumentados de tamaño. Esqueleto torácico sin lesiones traumáticas ni destructivas.

Impresión diagnóstica:
Examen sin signos de diseminación intratorácica. .